Tomografía computada de tórax

Descripción de hallazgos:
Árbol traqueo-bronquial principal permeable. Pulmones adecuadamente insuflados. En el segmento posterior del lóbulo superior derecho se aprecia opacidades nodulares y en árbol en brote. Leve engrosamiento el intersticio peribroncovascular perihiliar bilateral. Derrame pleural laminar bilateral. Atelectasias subsegmenterias bibasales. Corazón de tamaño normal. Pericardio sin alteraciones. Leve dilatación de la aorta descendente, mide 34 mm. Cayado de la vena acigos prominente. No se observan linfonodos mediastínicos aumentados de tamaño.

Impresión:
Opacidades centrolobulillares y en árbol en brote en el segmento posterior del lóbulo superior derecho, que puede corresponder a un foco de bronquiolitis infecciosa. Correlacionar con clínica. Signos tenues de congestión pulmonar. Leve derrame pleural bilateral. Finas atelectasias subsegmenterias bibasales. Leve dilatación de la aorta torácica descendente.